Tomografía computada de tórax

Descripción de hallazgos:
Vía aérea principal principales permeables. Finas atelectasias subsegmentarias en los segmentos posteriores de los lóbulos inferiores. Trazas de enfisema. No se observan nódulos pulmonares sospechosos, derrame pleural ni neumotórax. No se identifican linfonodos mediastínicos aumentados de tamaño. Los visualizados en la grasa epicárdica permanecen de similar tamaño. Corazón de tamaño normal, con calcificaciones del la válvula mitral. Pericardio fino. Grandes vasos mediastínicos de trayecto y calibre normales. Nódulos tiroideos algunos calcificados. Espondilosis dorsal multisegmentaria. Reservorio de quimioterapia subcutáneo sobre el pectoral mayor izquierdo con catéter con extremo distal en vena cava superior.

Impresión:
Sin evidencias de diseminación intratorácica. Resto sin cambios